Tomografía computada de tórax
Hallazgos: Árbol traqueo-bronquial principal permeable. Pulmones sin imágenes de condensación ni nódulos sospechosos. Algunas atelectasias subsegmentarias asociadas a escasas bronquiectasias cilíndricas y calcificaciones en el segmento posterior del lóbulo superior derecho, de aspecto cicatricial. Algunas opacidades en vidrio esmerilado de distribución parcheada en los lóbulos inferiores, sin bronquiectasias por tracción ni panalización. Opacidades reticulares finas en segmentos posteriores de lóbulos inferiores. Leve enfisema pulmonar centrolobulillar y paraseptal predominantemente hacia los lóbulos superiores. Superficies pericárdica sin alteraciones. No se observa derrame pleural. Corazón de tamaño normal. Aorta elongada, con leve dilatación del arco aórtico de hasta 35 mm. Resto de los grandes vasos mediastínicos de trayecto y calibre normales. No se observa linfonodos mediastínicos aumentados de tamaño. Linfonodos hiliares pulmonares bilaterales de hasta 8 mm, inespecíficos. Esqueleto torácico sin lesiones destructivas ni infiltrativas evidentes.
Impresión: Vidrio esmerilado en lóbulos inferiores, inespecífico, que puede ser de origen inflamatorio o traducir enfermedad intersticial inicial. Leve enfisema pulmonar.